TC de tórax

Antecedentes clínicos:
Radiografía de tórax alterada. Evaluación.

Hallazgos:
Tráquea y bronquios permeables. No se observan focos de condensación ni nódulos mayores de 5 mm. Superficies pleurales normales. Aorta torácica y arteria pulmonar de calibre conservado. Corazón de tamaño normal. Linfonodos hiliares y mediastínicos sin alteraciones. Ensanchamiento mediastínico superior dado por tejido adiposo (lipomatosis). Linfonodos hiliares y mediastínicos de tamaño normal. Lesión lipomatosa intramuscular de la región dorsal izquierda de 7 x 3 cm. Colelitiasis. Nódulo suprarrenal derecho, posiblemente un adenoma.

Impresión:
Lipomatosis mediastínica. Masa lipomatosa dorsal izquierda.